Tomografía computada de tórax

Hallazgos:
Se logra adecuado contraste a nivel de arteria pulmonar y ramas segmentarias. No se observan defectos de llene sugerentes de trombos. Arteria pulmonar a nivel de la bifurcación de calibre normal. Cámaras cardiacas de tamaño normal, sin desviación de septo y con relación VD/VI menor a 1. Árbol tráqueo-bronquial principal permeable. Grandes vasos mediastínicos de trayecto y calibre normal. Pulmones bien insuflados. Opacidades en vidrio esmerilado bilaterales de predominio basal perifericas algunas ovaladas. consolidaciones bibasales. leve derrame pleural bilateral. No se observa linfonodos mediastínicos aumentados de tamaño.

Impresión:
Hallazgos altamente sugerentes de neumonia COVID 19 - Patron tipico. Examen negativo para tromboembolismo pulmonar. leve derrame pleural bilateral.